TC de tórax
Hallazgos: Vía aérea principal permeable. Múltiples nódulos y masas sólidas pulmonares bilaterales multisegmentarias, de diferente tamaño y distribución azarosa, compatibles con implantes secundarios de primario conocido. Al lado izquierdo la mayoría de las lesiones han disminuido de tamaño, sin embargo se identifica la presencia de dos lesiones que han auemtado de tamaño, en el segmento basal posterior (de 7 a 10mm) y en el segmento anterior del lóbulo superior (de 6mm a 13 mm). Al lado derecho la mayoría de las lesiones ha disminuido de tamaño excepto la lesión ubicada en el segmento basal posterior, la cual aumentó de tamaño, de 31 a 35mm de diámetro mayor. No se observan imágenes de condensación. Grandes vasos mediastínicos de trayecto y calibre normales. No se observa derrame pleural ni neumotórax. No se identifican linfonodos mediastínicos mayores de 10 mm. Cavidades cardiacas de tamaño normal.
Impresión diagnóstica: Masas y nódulos pulmonares bilaterales compatibles con implantes secundarios de primario conocido; la mayoría de ellas han disminuido de tamaño excepto 2 lesiones a izquierda y 1 a derecha que aumentaron de diámetro.